Informe de TC de tórax
Hallazgos: Tronco y ramas principales de la arteria pulmonar de calibre normal y permeables. No se observa tromboembolismo. Aorta torácica de calibre normal. Calcificación y presencia stent en arteria coronaria DA. Corazón aumentado de tamaño, hipertrofia concéntrica del VI. Mínimo derrame pericárdico, no hay derrame pleural. Vía aérea central permeable. Parénquima pulmonar parcialmente insuflado, atelectasias subsegmentarias del lóbulo medio, língula. No hay derrame pleural. Placas calcificadas no complicadas del arco aórtico, no observo signos de disección ni hematoma mural.
Impresión: Examen negativo para tromboembolismo pulmonar y síndrome aórtico agudo. Ateromatosis aortocoronaria, hipertrofia concéntrica del VI.